Tomografía computada de tórax

Antecedentes clínicos:
Cáncer de recto tratado. Se compara con examen de mayo de 2015.

Hallazgos:
Vía aérea principal permeable. No se observa focos de condensación ni nódulos pulmonares sospechosos. Pequeño nódulo de 3 mm en el lóbulo superior derecho (imagen 68), sin cambios, posiblemente calcificado. No se observa derrame pleural. Grandes vasos mediastínicos permeables y de calibre conservado. Corazón de tamaño normal. Linfonodos mediastínicos normales. Reservorio subcutáneo pectoral derecho con catéter con extremo distal en vena cava superior. Esqueleto torácico sin lesiones destructivas. Tiroides heterogénea. Nódulo bien definido en el tejido adiposo subcutáneo de la región pectoral derecha, inespecífico y sin cambios.

Impresión diagnóstica:
Sin cambios significativos.